Tomografía computada de tórax

Hallazgos:
Examen técnicamente adecuado, con buena opacificación de la aorta, sin artefactos de movimiento. Aorta de tamaño normal, en sus distintos segmentos visibles, sin imágenes sugerentes de disección aortica ni hematoma intramural. Tronco de la arteria pulmonar de diámetro normal, mide hasta 23 mm. Cámaras cardiacas de tamaño conservado, con relación VD/VI menor a 1. Grandes vasos mediastínicos sin alteraciones. No se observan linfonodos mediastínicos mayores de 10 mm de diámetro menor. Superficies pleurales y pericardio sin alteraciones. No se observa derrame pleural. Árbol traqueo-bronquial principal permeable. Discreta atelectasia lineal subsegmentaria basal izquierda. Pulmones adecuadamente insuflados, sin imágenes de condensación ni nódulos sospechosos. Esqueleto torácico sin lesiones.

Impresión:
Examen sin hallazgos de patología aortica aguda. Discreta atelectasia lineal subsegmentaria basal izquierda.